Hallazgos:
Vía aérea principal permeable. No se observan signos de condensación ni nódulos sospechosos de malignidad. Superficies pleurales y pericárdica sin alteraciones. Corazón de tamaño normal. Grandes vasos mediastínicos de calibre y trayecto conservado, con placas ateromatosas calcificadas en el arco aórtico y principales vasos supraaórticos. No se identifican adenopatías mediastínicas. Extensión de la colección cervical a través del mediastino posterior, de ubicación pre vertebral hasta el cuerpo vertebral de T8, con realce periférico ante la administración del medio contraste. Esqueleto torácico sin lesiones traumáticas ni destructivas.

Impresión:
Extensión de las colecciones cervicales a través del mediastino posterior hasta el nivel de T8. Ateromatosis aórtica.